Hallazgos: Aorta permeable, de calibre normal con algunas placas calcificadas en el arco. Corazón de tamaño normal. No se observan adenopatías mediastínicas. Ascenso gástrico a cavidad torácica a través del hiato diafragmatico. Tráquea y bronquios principales permeables. Leve derrame pleural derecho y moderado a izquierda, asociado a atelectasias subsegmentarias basales derechas y del lóbulo inferior izquierdo. Se observan al menos 8 nódulos pulmonares de hasta 6 mm en ambos campos pulmonares. Se observan múltiples adenopatías cervicales supraclaviculares izquierdas, de hasta 3 cm de diámetro mayor.
Impresión: Examen negativo para tromboembolismo pulmonar. Hernia hiatal con ascenso gástrico. Derrame pleural bilateral, mayor a izquierda con atelectasias bibasales. Nódulos pulmonares bilaterales que pudiesen corresponder a implantes secundarios.